Informe de TC de tórax

Hallazgos:
Tráquea y bronquios principales permeables. Se observa engrosamiento de las paredes bronquiales de predominio basal. No se observan imágenes de condensación ni nódulos sospechosos. No se observa derrame pleural. Corazón levemente aumentado de tamaño. Calcificaciones en la válvula aórtica. Leve cantidad de líquido pericárdico. Dilatación de la aorta ascendente, mide 42 mm en la raíz y 46 mm. en la porción tubular. Resto de grandes vasos mediastínicos de trayecto y calibre conservado. Extensa ateromatosis aórtica calcificada que se distribuye en cayado y aorta descendente. También hay placas cálcicas en la raíz y no se observan calcificaciones en la porción tubular. Aterosclerosis coronaria y de vasos supraaórticos. No se observa linfonodos mediastínicos aumentados de tamaño. Esqueleto torácico sin lesiones destructivas.

Impresión diagnóstica:
Cardiomegalia. Valvulopatía aórtica. Dilatación de aorta ascendente. Leve derrame pericárdico. Ateromatosis aorto coronaria.